Hallazgos: Nódulos centro lobulillares en ambos lóbulos inferiores y algunos focos de condensación lobulillares hacia los segmentos basales posteriores compatibles con bronquiolitis infecciosa y focos neumónicos respectivamente. Pequeño foco de condensación periférico en el segmento lingular superior. Cámaras cardíacas de tamaño normal. Árbol traqueo bronquial principal permeable. Catéter en vena cava superior. Sonda transesofágica avanzada hasta abdomen.